TC DE TÓRAX
ANTECEDENTES: CA de ovario.
HALLAZGOS: Tráquea y bronquios permeables, de calibre normal. Parénquima pulmonar sin focos de condensación ni nódulos sospechosos. No se observa derrame pleural. Aorta torácica y arteria pulmonar de calibre conservado. Corazón de tamaño normal. No se observan linfonodos mediastínicos o hiliares aumentados de tamaño. Adenopatías retrocrurales de hasta 16 mm de diámetro. No se identifican lesiones óseas.
IMPRESIÓN: Adenopatías retrocrurales.